Informe de TC de tórax
Descripción de hallazgos: Árbol tráqueo-bronquial principal permeable. Pulmones bien insuflados, sin imágenes de condensación. Enfisema pulmonar. Nódulo de 7 mm en el segmento anterior del lóbulo superior derecho. Nódulos de 2 mm en el l´bulo medio, calcificado. No se observa derrame pleural ni neumotórax. Grandes vasos mediastínicos de trayecto y calibre normales. Linfonodos mediastínicos de tamaño normal. Corazón de tamaño normal. Pequeña hernia hiatal por deslizamiento.
Impresión: Nódulo pulmonar derecho de naturaleza indeterminada estable en tamaño. Pequeño granuloma calcificado.